Tomografía computada de tórax

Hallazgos:
Vía aérea principal permeable. Pequeños nódulos pulmonares bilaterales menores de 4 mm, sin cambios de tamaño respecto a examen previo. No se observan nuevos nódulos pulmonares. No se observan focos de condensación. No se observa derrame pleural ni alteración de la superficie pleural. Grandes vasos mediastínicos de trayecto y calibre normales. Corazón de tamaño normal. No se observa derrame pericardico. No se observa linfonodos mediastínicos aumentados de tamaño. Reservorio de quimioterapia en pared torácica anterior derecha con catéter con extremo en insinuado en aurícula derecha.

Impresión:
Pequeños nódulos pulmonares bilaterales estables en tamaño.